Tomografía computada de tórax
Descripción de hallazgos: Aumento significativo del número y tamaño de los múltiples nódulos pulmonares sólidos bilaterales de distribución al azar. En particular, el nódulo del segmento apical del lóbulo superior derecho mide actualmente 15 mm (previo 6 mm, imagen 69) y el nódulo del segmento superior del lóbulo inferior izquierdo mide actualmente 20 mm (previo 13 mm, imagen 125). No se observan focos de condensación. No se observa derrame pleural. Corazón de tamaño normal. Grandes vasos mediastínicos de calibre y trayecto conservados. Aterosclerosis aórtica y de arterias coronarias. Aumento del número y tamaño de las adenopatías hiliares, de predominio a derecha, donde alcanzan un diámetro de hasta 28 mm. Adenopatías mediastínicas paratraqueal inferior derecha y subcarinal de 17 mm. No se observan lesiones óseas infiltrativas. Elementos de osteosíntesis en columna cervical baja.
Impresión: Significativo aumento del número y tamaño de los nódulos pulmonares bilaterales y de las adenopatías hiliares y mediastínicas. Ateromatosis aórtica y coronaria.